Hallazgos:
Tráquea y bronquios centrales permeables. Escasas imágenes de impactación mucosa bronquial en el lóbulo superior derecho. No observo nódulos sospechosos. No observo signos de enfermedad intersticial. No hay adenopatías mediastínicas. Grandes vasos del mediastino y corazón de tamaño y configuración normal. Escasas calcificaciones en el arco aórtico.

Impresión:
Sin evidencias de diseminación torácica de primario conocido.